TOMOGRAFÍA COMPUTADA DE TÓRAX
HALLAZGOS: Árbol traqueo bronquial principal permeable. No se observan focos de condensación. El nódulo pulmonar de lóbulo medio adosado a un vaso (imagen 222), sin cambios significativos. El nódulo sólido pulmonar del lóbulo inferior izquierdo (imagen 252) no presenta variaciones en su forma y tamaño. No han aparecido nuevos nódulos pulmonares. No se observa derrame pleural ni neumotórax. Pericardio sin alteraciones. Corazón de tamaño normal. Grandes vasos mediastínicos de calibre y trayecto normales. No se observan linfonodos mediastínicos aumentados de tamaño. Esqueleto torácico sin imágenes traumáticas ni infiltrativas evidentes.
IMPRESIÓN: Nódulos pulmonares estables y de carácter benigno.